Antecedentes:
TU gástrico.

Descripción de hallazgos:
Tráquea y bronquios permeables. Artefactos de movimiento que limitan la evaluación. Enfisema pulmonar de predominio centrolobulillar, mayor en las regiones superiores. Opacidad nodular alargada en el lóbulo medio adyacente a la cisura menor, de aspecto benigno. Nódulo de 5 mm en el lóbulo inferior izquierdo (imagen 136). No se observa derrame pleural. Aorta torácica y arteria pulmonar de calibre conservados. Placas de ateroma en la pared aórtica y troncos supraaórticos. Calcificación en arterias coronarias. Corazón de tamaño dentro de límites normales. No se observan adenopatías hiliares o mediastínicas. Estructura ósea sin lesiones.

Impresión diagnóstica:
Enfisema pulmonar. Pequeño nódulo pulmonar izquierdo de naturaleza indeterminada. Aterosclerosis aórtica y coronaria.